Hallazgos: Árbol traqueo bronquial principal permeable. No se observa imágenes de condensación. Nódulo sólido de 4 mm en el segmento basal posterior del lóbulo inferior izquierdo (imagen 241), sin cambios respecto a examen previo. Superficies pleurales y pericardio sin alteraciones. Corazón de tamaño normal. Grandes vasos mediastínicos de trayecto y calibre conservado. Linfonodos mediastínicos de tamaño normal. Esqueleto torácico sin lesiones traumáticas ni infiltrativas evidentes. Reservorio de quimioterapia en pared torácica superior izquierda. Catéter con extremo distal en vena cava superior.
Impresión: Nódulo en lóbulo inferior izquierdo, sin cambios respecto a examenes previos.